Informe de TC de tórax
Descripción de hallazgos: Árbol traqueo-bronquial principal permeable. Leve enfisema paraseptal y trazas de enfisema centrolobulillar, de predominio en lóbulos superiores. Tenues opacidades centrolobulillares en vidrio esmerilado de predominio en lóbulos superiores. Engrosamiento difuso de las paredes bronquiales. Superficies pleurales y pericardio sin alteraciones. Corazón de tamaño normal. Grandes vasos mediastínicos de calibre y trayecto conservado. Extensa ateromatosis de vasos supraaórticos, arco aórtico y aorta descendente, con escasas calcificaciones. No se identifican adenopatías mediastínicas. Adenopatía hiliar derecha de 8 mm, inespecífica. Esqueleto torácico sin lesiones infiltrativas evidentes. Leve espondilosis dorsal.
Impresión: Enfisema pulmonar leve, asociado a signos de bronquiolitis respiratoria y engrosamiento de las paredes bronquiales, en el contexto de patología relacionada al hábito tabáquico. Adenopatía hiliar derecha. Ateromatosis aórtica.